Hallazgos: Aorta torácica de calibre y trayecto normal, con placas de ateroma calcificadas y no calcificadas que se extienden hacia los vasos supraaórticos. No se identifican imágenes sugerentes de disección, hematoma intramural o úlcera penetrante. Tronco de la arteria pulmonar mide 32 mm permeable, así como sus ramas principales. Corazón aumentado de tamaño a expensas de las aurículas. Calcificaciones coronarias. Se identifican imágenes hipodensas en atrio derecho y orejuela ipsilateral, adheridas a la pared, de un espesor máximo de 10 mm, con escaso realce en fase tardía, sugerentes de trombo intracavitario. Derrame pericárdico laminar. Tráquea y bronquios principales permeables. Enfisema centrolobulillar leve. Nódulos centrolobulillares periféricos de los lóbulos superiores y de los segmentos superiores de los lóbulos inferiores, posiblemente por bronquiolitis respiratoria en relación con hábito tabáquico. Foco de vidrio esmerilado peribroncovascular periférico en el segmento anterior del lóbulo superior izquierdo. No se observan focos de condensación ni nódulos pulmonares sospechosos. Superficies pleurales sin alteraciones. Linfonodo de 11 mm paratraqueal inferior derecho. Esqueleto tóracico sin lesiones traumáticas ni destructivas. Hernia hiatal de 69 mm, con ascenso de tejido adiposo, fondo y cuerpo gástrico y linfonodos aumentados de tamaño hasta 14 mm, a través de un defecto de 50 mm.
Impresión diagnóstica: Trombo intracavitario en atrio derecho. Mínimo derrame pericárdico. Enfisema pulmonar. Foco de vidrio esmerilado del lóbulo superior izquierdo, inespecífico. Dilatación del tronco pulmonar. Ateromatosis aortocoronaria. Hernia hiatal.